Informe de TC de tórax
Hallazgos: Aorta torácica de calibre normal, no se observan flap de disección ni hematoma intramural, tampoco cambios inflamatorios perivasculares, presenta placa de ateroma parcialmente calcificada en el arco, de superficie irregular. Origen de los troncos supraaórticos permeables y de calibre normal. Tronco de la arteria pulmonar de calibre normal, mide 26 mm. Arteria pulmonar y sus ramas sin defectos de llene sugerentes de trombos. Corazón de tamaño normal. No se observa derrame pericárdico. Calcificaciones en arterias coronarias. Árbol traqueobronquial principal permeable. No se no se observan focos de condensación ni nódulos pulmonares de aspecto sospechoso. Superficies pleurales sin alteraciones. No identifico linfonodos mediastínicos aumentado de tamaño. No observo lesiones óseas de aspecto agresivo Nódulo tiroideo derecho calcificado de 9 mm.
Impresión: Ateromatosis aórtica. Nódulo tiroideo calcificado.